TC DE TÓRAX
DESCRIPCIÓN DE HALLAZGOS: Examen técnicamente adecuado, con buena opacificación de la arteria pulmonar y sus ramas. Defectos de llene periféricos en las ramas principales de la arteria pulmonar, observándose paso de contrastes a través del trombo derecho sugiriendo signos de recanalización. Se observan además defectos de llene centrales en ramas segmentarias ambos pulmones. Se asocia a dilatación del tronco de la arteria pulmonar que mide 35 mm de diámetro. Dilatación de cámaras cardiacas derechas, con desviación del septo interventricular hacia la izquierda y relación VD/VI algo mayor a 1. Severa dilatación de arterias bronquiales en forma bilateral, alcanzando los 6 mm a derecha. Resto de grandes vasos mediastínicos sin alteraciones. No se observan linfonodos mediastínicos aumentados de tamaño. Superficies pleurales y pericardio sin alteraciones. No hay derrame. Árbol traqueo-bronquial principal permeable. No se observan imágenes de condensación ni nódulos sospechosos. Discreto aumento de atenuación con patrón parcheado. Atelectasias subsegmentarias en ambas bases pulmonares. Cambios degenerativos en columna dorsal.
IMPRESIÓN: Tromboembolismo pulmonar con defectos agudos multisegmentarios asociados a defectos de llene con signos de cronicidad. Se asocia a signos de sobrecarga ventricular derecha. Algunos signos sugerentes de hipertensión pulmonar. . NOTA: se avisa a enfermera de sala, Srta. [NOMBRE], a las 13:40 hrs del 23/1/16.